Informe de TC de tórax
Hallazgos: El árbol traqueo bronquial principal se observa permeable. Nódulo de 4 mm de diámetro en el lóbulo medio, en situación paracisural. Nódulo de 4 mm de diámetro en el segmento basal lateral del lóbulo inferior izquierdo. Las estructuras vasculares mediastínicas no presentan alteraciones. No se observa linfonodos mediastínicos aumentados de tamaño. Cámaras cardíacas de tamaño normal. No se observa derrame pleural. No se observa derrame pericárdico.
Impresión: Pequeños nódulos de naturaleza indeterminada.